HALLAZGOS:
Tráquea y bronquios fuentes permeables. Grandes vasos mediastínicos de trayecto conservado. Aorta ascendente dilatada, de hasta 4,35 cm. Pulmones insuflados. Presenta nódulos sólidos bilaterales, algunos de ellos cavitados y otros espiculados. El mayor de ellos se ubica en el segmento posterior del lóbulo inferior derecho y alcanza los 3,4 cm y presenta bordes espiculados. Corazón aumentado de tamaño, con gruesas calcificaciones en pared inferior. Cirugía de revascularización miocárdica. Pericardio sin alteraciones No se observa linfonodos mediastínicos mayores de 10 mm. No se observa derrame pleural ni neumotórax. Calcificaciones parietales a nivel del arco aórtico y aorta descendente. Calcificación de arterias coronarias. Espondilosis dorsal.

IMPRESIÓN DIAGNÓSTICA:
Nódulos pulmonares bilaterales de aspecto neoplásico, algunos de ellos cavitados, sugerentes de implantes secundarios. Enfisema centrolobulillar y paraseptal. Cardiomegalia global. Ateromatosis aórtica y coronaria.